TC de tórax

Hallazgos:
Vía aérea principal permeable. Bronquiectasias cilíndricas en lóbulo medio. Foco de condensación en el segmento basal posterior del lóbulo inferior derecho de leve menor tamaño respecto a examen previo. Otro foco predominantemente de vidrio esmerilado en el mismo segmento, con extensión a los segmentos basal medial y segmento superior del lóbulo inferior. Atelectasias subsegmentarias en el lóbulo medio. Enfisema pulmonar centroacinar confluente y paraseptal sustancial en ambos lóbulos superiores y de menor cuantía en los segmentos superiores de ambos lóbulos inferiores. Superficies pleurales y pericardio sin alteraciones. Corazón de tamaño normal. Grandes vasos mediastínicos de trayecto y calibre normales. Adenopatías hiliar derecha de 13 mm, subcarinal y subaórtica de 10 mm cada una. Fracturas costales antiguas. Quiste simple renal izquierdo.

Impresión:
Focos de condensación en el lóbulo inferior derecho. Enfisema pulmonar moderado. Adenopatías hiliares y mediastínicas que impresionan reactivas. Se sugiere controlar.